HALLAZGOS: Examen técnicamente adecuado, con buena opacificación de la arteria pulmonar y sus ramas. No se observan defectos de llene en el árbol arterial pulmonar compatibles con trombos. Tronco de arteria pulmonar de 35 mm de diámetro. Corazón aumentado de tamaño, a expensas de cavidades izquierdas, con relación VD/VI menor a 1. Ateromatosis cálcica coronaria. Calcificaciones valvulares mitral y tricuspídea. Restantes vasos mediastínicos de calibre y trayecto conservado. Calcificaciones parietales del arco aórtico y vasos supraaórticos. Adenopatía paratraqueal baja derecha de 13 mm en el eje menor. Árbol traqueo-bronquial principal permeable. Extensas opacidades en vidrio esmerilado, algunas de ellas condensantes, difusas y de predominio periférico en todos los lóbulos pulmonares. Superficies pleurales y pericardio sin alteraciones. Esqueleto torácico sin lesiones traumáticas ni destructivas. De forma incidental se observa disminución difusa de la densidad hepática. Hernia epigástrica sin signos de complicación actual.
IMPRESIÓN: Examen negativo para tromboembolismo pulmonar. Extensas opacidades en vidrio esmerilado y condensantes compatibles con neumonía COVID 19. Ateromatosis aortocoronaria. Dilatación del tronco de la arteria pulmonar. Esteatosis hepática.